DESCRIPCIÓN DE HALLAZGOS:
Árbol traqueo-bronquial principal permeable. Pequeña traqueocele. No se observan imágenes de condensación ni nódulos sospechosos. Tenue enfisema pulmonar paraseptal. Superficies pleurales y pericardio sin alteraciones. Corazón de tamaño normal. Grandes vasos mediastínicos de trayecto y calibre normales. Linfonodos hiliares y mediastínicos de tamaño normal. Esqueleto torácico sin lesiones.

IMPRESIÓN DIAGNÓSTICA:
Enfisema pulmonar.